TOMOGRAFÍA COMPUTADA DE TÓRAX

HALLAZGOS:
Arbol tráqueo bronquial principal permeable. Patrón de atenuación en mosaico de perfusión, asociado a dilatación del tronco de la arteria pulmonar ( 39 mm) e imágenes lineales hipodensas intraluminales en relación a ambas arterias para los segmentos inferiores. Opacidades mal definidas en vidrio esmerilado periféricas y algunas peribroncovasculares, en ambos lóbulos inferiores y LM. Superficies pleurales y pericardio sin alteraciones. Corazón de tamaño aumentado. Grandes vasos mediastínicos de trayecto conservado. Placas ateromatosas de la pared aórtica y de vasos supra aórticos. No se observan linfonodos mediastínicos aumentados de tamaño. Pequeños nódulos tiroideos de hasta 7 mm principalmente en lóbulo tiroideo derecho. Tenue engrosamiento del arco anterior de la segundo arco costal izquierdo y derecho que pueden estar en el contexto de fractura antigua. Pequeña hernia de Bochdalek izquierda con contenido adiposo, sin signos de complicación.

IMPRESIÓN:
Dilatación del tronco de la arteria pulmonar asociado a imágenes lineales hipodensas intraluminales en sus ramas y patrón en mosaico de perfusión compatibles con hipertensión pulmonar secundario a TEP crónico. Opacidades en vidrio esmerilado de lóbulos inferiores y LM posiblemente de origen inflamatorio - infeccioso. Se sugiere controlar. Ateromatosis aórtica y de vasos supra aórticos. Leve cardiomegalia.